DESCRIPCIÓN DE HALLAZGOS: Árbol traqueobronquial principal permeable. No se observan imágenes de condensación. Nódulo en vidrio esmerilado de 4 mm en el segmento apical del lóbulo superior derecho (imagen 95). Nódulos calcificados aislados, benignos. Superficies pleurales sin alteraciones. Corazón de tamaño normal. No se identifica derrame pericárdico. Grandes vasos mediastínicos de calibre trayecto normales. Leve ateromatosis cálcica aórtica y de vasos supraaórticos. Adenopatías paratraqueales inferiores derechas de hasta 11 mm. Esqueleto torácico sin lesiones de aspecto agresivo. Cambios degenerativos multisegmentarios de la columna dorsal.
IMPRESIÓN DIAGNÓSTICA: Adenopatías paratraqueales. Pequeño nódulo en vidrio esmerilado, de naturaleza indeterminada. Ateromatosis aórtica y supraaórtica.